Tomografía computada de tórax
Hallazgos: Se obtiene adecuado contraste de la arteria pulmonar y sus ramas, hubo artefacto de movimiento respiratorio. En estas condiciones la arteria pulmonar, sus ramas principales, segmentarias y subsegmentarias no presentan defectos de llene evidentes. El tronco de la arteria pulmonar mide 2.4 cm. La relación ventrículo derecho-ventrículo izquierdo es menor a 1, y el corazón presenta adecuado tamaño. Aorta de trayecto y calibre dentro de límites normales. Areas de vidrio esmerilado parcheadas en la base pulmonar derecha. En el segmento basal lateral del lóbulo inferior derecho se identifica una imagen nodular de 4 mm. Arbol tráqueo bronquial permeable. En el segmento basal posterior y anterior del lobulo superior a derecha se identifican algunas bronquiectasias cilíndricas. No se identifican linfonodos mediastínicos aumentados de tamaño.
Impresión diagnóstica: Examen negativo para TEP.